Tomografía computada de tórax

Hallazgos:
Árbol traqueo-bronquial principal permeable. Mínimo enfisema paraseptal en segmento apicoposterior del lóbulo superior izquierdo. No se identifican imágenes de condensación ni nódulos sospechosos. Superficies pleurales y pericardio sin alteraciones. Corazón de tamaño normal. Múltiples colaterales venosas en la extremidad superior derecha. Grandes vasos mediastínicos es de trayecto y calibre normales. No se observan linfonodos mediastínicos aumentados de tamaño. Lesión lítica, bien definida y de borde esclerótico en el cuerpo vertebral de T11, de aspecto no agresivo.

Impresión:
Mínimo foco de enfisema paraseptal el LSI. Colaterales venosas en extremidad superior derecha, inespecífico. Lesión lítica de T11, de aspecto nueva sido.